Informe de TC de tórax
Descripción de hallazgos: Vía aérea principal permeable. No se observa imágenes de condensación. Leve enfisema centrolobulillar bilateral. Algunos nódulos pulmonares bilaterales menores de 3 mm. No se observa derrame pleural. Grandes vasos mediastínicos de trayecto y calibre conservados. Corazón de tamaño normal. Calcificaciones en arterias coronarias. Linfonodos mediastínicos e hiliares de tamaño normal, con linfonodo hiliar derecho calcificado.
Impresión diagnóstica: Enfisema pulmonar leve. Ateromatosis cálcica de arterias coronarias. Pequeños nódulos pulmonares bilaterales de naturaleza indeterminada.